TC de tórax
Descripción de hallazgos: Árbol traqueo-bronquial principal permeable. Pulmones sin imágenes de condensación ni nódulos. Superficies pleurales y pericardio sin alteraciones. Corazón de tamaño normal. Grandes vasos mediastínicos de trayecto y calibre normales. No se observan linfonodos mediastínicos aumentados de tamaño. Persiste sin variación significativa la masa paraesofágica inferior derecha, con densidad de partes blandas, homogénea, mantiene estrecha relación con la vena pulmonar inferior derecha, comprime la vena cava inferior y el esófago distal, manteniéndose planos de clivaje entre las estructuras, mide 57 x 43 x 65 mm en los ejes transverso, anteroposterior y longitudinal respectivamente. Esqueleto torácico sin lesiones.
Impresión: Masa mediastínica posteroinferior derecha, sin variación significativa. Puede ser de utilidad complementar estudio con RM con contraste.